TC de tórax

Hallazgos:
Arteria pulmonar y sus ramas principales permeables, de calibre y trayecto conservados, sin imágenes intraluminales sugerentes de trombos. Tronco de arteria pulmonar de calibre normal, mide hasta 21mm. Aorta de trayecto y calibre normales Cavidades cardíacas de características habituales. La relacin ventruculo derecho/ventriculo izquierdo es menor a 1. No observo linfonodos mediastinicos aumentados de tamaño. Tráquea y bronquios principales permeables. Con respecto al examen previo se ha agregado derrame pleural bilateral leve con condensación atelectásica bibasal. Nódulos en vidrio esmerilado en el lóbulo superior izquierdo sin cambios con respecto a examen previo.

Impresión:
Examen sin evidencia de trombo-embolismo pulmonar. Derrame pleural bilateral. Condensacion bibasal mayor a izquierda. Nodulos en vidrio esmerialdo en el lobulo superior izquierdo que podrian corresponder a proceso infeccioso.